Informe de TC de tórax

Antecedentes:
Neumonía grave, compromiso de conciencia súbito, PCR.

Descripción de hallazgos:
Tráquea permeable. Tubo traqueal a 41 mm de la carina. Contenido hipodenso que ocupa completamente el lumen del bronquio intermedio y los bronquios distales, posiblemente secreciones. También hay contenido hipodenso en los bronquios periférico del LII. Severo neumotórax derecho, con mínima desviación de la línea media hacia contralateral. Atelectasia parcial de los lóbulos inferiores, mayor a derecha. Algunos nódulos pulmonares bilaterales alargados, con calcificaciones periféricas, que impresionan en relación con el árbol bronquial, el mayor a derecha de 32 mm en el LS y a izquierda de 23 mm en el segmento apicoposterior posterior de LSI. No se observa imágenes categóricas de condensación ni nódulos sospechosos. Enfisema centrolobulillar y paraseptal bilateral, mayor en lóbulos superiores. Derrame pleural laminar bilateral. Grandes vasos mediastínicos permeables y de calibre conservado. Placas de ateroma parietales mixtas aórticas, algunas de superficie irregular en aorta descendente. Corazón de tamaño normal. Calcificaciones coronarias. Linfonodos mediastínicos de tamaño normal. Calcificación en el istmo tiroideo. Catéter yugular derecho con extremo distal en vena cava superior. Acuñamiento del cuerpo vertebral T12.

Impresión:
Severo neumotórax derecho. Ocupación bronquial por contenido hipodenso en lóbulos inferiores, mayor derecha asociada a atelectasias basales, posiblemente en contexto de aspiración. Nódulos pulmonares bilaterales, que por sus características, impresionan corresponder a broncoceles. Enfisema pulmonar. Derrame pleural laminar bilateral. Ateromatosis aortocoronaria.